TC de tórax
Hallazgos: Vía aérea tráqueo bronquial permeables. Pulmones insuflados sin imágenes de condensación o nódulos mayores a 3 mm. Leve enfisema paraseptal a izquierda. Se observa imagen con patrón reticular intralobulillar en zonas basales bilaterales periféricas. Superficies pleurales y pericárdicas sin alteraciones. Corazón de tamaño normal. El tronco de la arteria pulmonar mide 28 mm. y la aorta ascendente mide 35 mm. Grandes vasos mediastínicos de calibre y trayecto normal. Ganglio subaórtico de 10 mm. Esqueleto óseo torácico sin alteraciones destructivas.
Impresión: Leve enfisema pulmonar. Hallazgos sugerentes de bronquiolitis con enfermedad intersticial asociada al tabaco. Linfonodo subaórtico levemente aumentado de tamaño.